TC DE TÓRAX

HALLAZGOS:
Examen técnicamente adecuado, con buena opacificación de la arteria pulmonar y sus ramas. No se observan defectos de llene en el árbol arterial pulmonar compatibles con trombos. Tronco de la arteria pulmonar de 23 mm de diámetro. No se identifican signos de disección aortica ni hematoma intramural. Cámaras cardiacas de tamaño conservado, con relación VD/VI < 1. Ateromatosis cálcica de ambas arterias coronarias. Grandes vasos mediastínicos sin alteraciones. No se observan linfonodos mediastínicos aumentados de tamaño. Superficies pleurales y pericardio sin alteraciones. Árbol traqueo-bronquial principal permeable. Pulmones adecuadamente insuflados, sin imágenes de condensación. Nódulo subsólido aproximadamente de 10 mm en el segmento apicoposterior izquierdo. Hernia hiatal por deslizamiento. Esqueleto torácico sin lesiones.

IMPRESIÓN:
Examen sin evidencias de tromboembolismo pulmonar ni de disección aortica. Nódulo subsólido pulmonar izquierdo, de naturaleza indeterminada. Se sugiere controlar Ateromatosis cálcica de ambas coronarias. Hernia hiatal por deslizamiento.